Descripción de hallazgos: Árbol traqueo-bronquial principal permeable. Atelectasia de lóbulo inferior derecho y parte del lóbulo medio. Varios nódulos pulmonares, bilaterales, de hasta 8 mm, de distribución al azar, algunos cavitados. Derrame pleural bilateral de moderada cuantía, mayor a derecha. Pericardio sin alteraciones. Corazón de tamaño normal. Grandes vasos mediastínicos de trayecto y calibre normales. Vasos supraaórticos elongados. Leve ateromatosis aortica calcificada. Dilatación y defectos de llene en ramas arteriales pulmonares segmentarias y subsegmentarias de los lóbulos superiores y lóbulo inferior izquierdo compatibles con trombos, en este estudio no angiográfico. No se observa linfonodos mediastínicos aumentados de tamaño. Esqueleto torácico sin lesiones traumáticas ni infiltrativas evidentes. Catéter venoso central subclavio izquierdo con extremo distal en vena cava superior.
Impresión: Derrame pleural bilateral, de moderada cuantía, mayor a derecha. Tromboembolismo pulmonar de aspecto agudo bilateral. Atelectasia completa lóbulo inferior derecho y parcial de lóbulo medio. Múltiples nódulos pulmonares, de aspecto secundario. Ateromatosis aortica calcificada.